TC de tórax
Hallazgos: Árbol traqueo-bronquial principal permeable. Pulmones sin imágenes de condensación. Atelectasia parcial del lóbulo medio. Los nódulos paracisurales derechos y del lóbulo medio no muestran cambios significativos respecto a estudios previos. No han aparecido nuevos nódulos. No se observa derrame pleural. Linfonodos mediastínicos sin variaciones significativas. Persiste la leve dilación de aorta ascendente (41 mm de diámetro) sin cambios. Placas ateromatosas calcificadas en aorta y arterias coronarias. Corazón levemente aumentado de tamaño.
Impresión: Nódulos pulmonares derechos, de aspecto no agresivo, sin cambios respecto a estudios previos. Leve dilatación de aorta ascendente. Cardiomegalia. Ateromatosis aortocoronaria.